TC de tórax

Descripción de hallazgos:
Árbol tráqueo-bronquial principal permeable. No se observa focos de condensación ni nódulos pulmonares mayores de 6 mm. Superficies pleurales y pericardio sin alteraciones. Corazón de tamaño normal. Grandes vasos mediastínicos de trayecto y calibre normales. No se identifica linfonodos mediastínicos aumentados de tamaño. Esqueleto torácico sin lesiones traumáticas ni destructivas.

Impresión:
Examen sin hallazgos patológicos.